Tomografía computada de tórax
Hallazgos: Tráquea y bronquios principales permeables. Pulmón izquierdo de menor volumen, en relación a masa y engrosamiento pleural nodular, concéntrico, que mide hasta 72 mm de grosor mayor, la cual a nivel del hilio oblitera los bronquios lingular inferior y de los segmentos basales inferiores generando atelectasia de estos segmentos. Además contacta los vasos mediastínicos, destacando oclusión casi completa de la vena pulmonar superior izquierda, la que presenta un trayecto filiforme de 11 mm de largo dentro de la masa. En la pared torácica produce invasión del plano de los músculos intercostales entre el 5to y 6to arco intercostal. Además la masa infiltra focalmente el pericardio en su aspecto lateral izquierdo, así como la grasa epipericárdica El pulmón derecho presenta engrosamiento septal nodular con múltiples opacidades en vidrio esmerilado e incontables micronodulos. Mínimo neumotórax intracisural y basal derecho. No se observa derrame pleural. Corazón de tamaño normal. Linfonodos mediastínicos de tamaño conservado Lesiones escleróticas múltiples del esqueleto visible.
Impresión: Masa neoplásica infiltrativa de la cavidad pleural izquierda muy sugerentes de mesotelioma. Hay signos de invasión de la grasa extrapleural, espacios intercostales, pericardio y tejido adiposo mediastinico epipericárdico. Signos de linfangitis carcinomatosa derecha. Lesiones escleróticas óseas secundarias. Leve neumotórax derecho.